Informe de TC de tórax

Hallazgos:
Examen técnicamente adecuado con buena opacificación de la arteria pulmonar y sus ramas. No se identifican defectos de llene en el árbol arterial pulmonar compatibles con trombos. Tronco de la arteria pulmonar de calibre normal, mide 25 mm de diámetro. Cámaras cardiacas de tamaño conservado con relación VD/VI menor a 1. Grandes vasos mediastínicos sin alteraciones. No se observa linfonodos mediastínicos aumentados de tamaño. Derrame pleural bilateral de moderada cuantía, mayor a derecha. No observo signos de encapsulamiento. Pericardio sin alteraciones. Tubo endotraqueal a 20 mm de la carina.secreciones en bronquio principal izquierdo. Resto de árbol traqueo bronquial principal permeable. Atelectasias de aspecto pasivo bibasales, mayor a derecha. No se identifican imágenes de condensación, ni nódulos. Catéter venoso subclavio izquierdo con su extremo distal insinuado en vena cava superior. Esqueleto torácico sin lesiones infiltrativas. Antecedentes de esofagectomia total con interposición de colon en mediastino y hemitórax derecho, con sonda enteral en su lumen avanzada hacia abdomen. Ateromatosis cálcica aórtica y de vasos supra aórticos.

Impresión:
Examen sin evidencias de trombo embolismo pulmonar. Derrame pleural bilateral mayor a derecha. Atelectasias bibasales de aspecto pasivo mayor a derecha. Ateromatosis cálcica aórtica y de troncos supra aórticos.